TC de tórax

Hallazgos:
Árbol traqueobronquial permeable. No se observa focos de condensación. Bandas atelectásicas en bases pulmonares y en el lóbulo medio. Imágenes quísticas aéreas en lóbulo inferior derecho sin cambios respecto estudio previo y trazas de enfisema centroacinar. Leve derrame pleural a derecha, de mayor magnitud del estudio previo. Aorta ascendente aumentada de calibre, mide 40 mm. Presenta imágenes endoluminales lineales y nodulares en relación a la pared anterolateral derecha hipodensas asociadas a leve aumento de atenuación del tejido adiposo adyacente. No se observa colecciones mediastínicas. Arteria pulmonar y aorta descendente de calibre conservado. Ateromatosis aórtica. Corazón aumentado de tamaño a expensas de aurícula izquierda. Reemplazo valvular aórtico y mitral. Menor cuantía del derrame pericárdico. En el lumen de la aurícula izquierda, dependiente de la pared posterolateral izquierda se observa una imagen alargada hipodensa de aproximadamente 26 mm de longitud por 3 mm de espesor. Adenopatías paratraqueales inferiores de hasta 11 mm. No se observan lesiones óseas destructivas en el esqueleto torácico. Suturas esternales continuas, bien alineadas. Electrodos epicárdicos. Se ha retirado catéter venoso central. Pequeños nódulos tiroideos bilaterales.

Impresión:
Dilatación de aurícula izquierda. Disminución del derrame pericárdico. Leve derrame pleural derecho. Adenopatías mediastínicas. Nódulos tiroideos.